TC de tórax
Hallazgos: Árbol traqueo-bronquial principal permeable. Persiste el foco de condensación en segmento superior del lóbulo inferior derecho, sin cambios, presenta densidad heterogénea, contacta la superficie pleural de la cisura mayor y de la periferia. Nódulo cavitado periférico del segmento apical del lóbulo superior derecho de 9 mm sin variaciones. Se han resuelto los pequeños focos de relleno alveolar periféricos del lóbulo superior derecho y ha disminuido significativamente en vidrio esmerilado bilateral. Las áreas de fibrosis descritas bilaterales extensas, caracterizadas por bronquiolectasias por tracción de predominio basal, retículo y vidrio esmerilado parcheado no han variado. No se observa panal. El enfisema paraseptal bilateral leve y el centroacinar leve a izquierda, sin cambios. Superficies pleurales y pericardio sin alteraciones. Corazón de tamaño normal. No se identifican linfonodos mediastínicos mayores de 10 mm. Resto del estudio sin cambios.
Impresión diagnóstica: Foco de condensación persistente del lóbulo inferior derecho y pequeño nódulo cavitado del lóbulo superior derecho, de aspecto neoplásico. Estabilidad de la enfermedad pulmonar difusa fibrosante bilateral, con patrón indeterminado para UIP, con significativa disminución de los focos de relleno alveolar del lóbulo superior derecho y del vidrio esmerilado, lo que probablemente refleja resolución de cuadro agudo sobreagregado.